TC de tórax
Descripción de hallazgos: Artefacto por movimiento respiratorio, que disminuye la calidad de imagen. Árbol traqueo-bronquial principal permeable. Atelectasia de gran parte de los lóbulos inferiores asociadas a derrame pleural bilateral moderado a derecha, donde además se observa tabicado y con discreto realce pleural. A izquierda se observa engrosamiento pleural difuso y leve derrame. No distingo nódulos pleurales o parenquimatosos sospechosos. Corazón de tamaño normal. Pericardio sin alteraciones. Grandes vasos mediastínicos de trayecto y calibre normales. Adenopatía paratraqueal superior derecha de 14 mm. También se observan algunas adenopatías de la cadena mamaria a derecha e intercostales basales izquierdas. Esqueleto torácico sin lesiones.
Impresión: Moderado derrame pleural derecho loculado y leve derrame pleural izquierdo asociado a engrosamiento pleural. Adenopatías mediastínica derecha y en cadenas mamarias internas. Atelectasias de lóbulos inferiores.